TOMOGRAFÍA COMPUTADA DE TÓRAX

ANTECEDENTES:
Estudio de adenopatías cervicales.

DESCRIPCIÓN DE HALLAZGOS:
Vía aérea permeable. Escasas secreciones en la tráquea. No se observan focos de condensación o nódulos sospechosos. No se observa derrame pleural. Aorta y arteria pulmonar de calibre conservado. Corazón de tamaño normal. Linfonodos hiliares y mediastínicos sin alteraciones. Esófago de grosor conservado. Linfonodos cervicales inferiores y axilares de tamaño normal. Nódulo tiroideo de 5 mm. Estructura ósea sin lesiones destructivas o infiltrativas.

IMPRESIÓN:
Examen sin hallazgos significativos.